Informe de TC de tórax
Descripción de hallazgos: Vía aérea central permeable. Pulmones de volumen normal, con mínimo enfisema en lóbulos superiores y algunas imágenes escasas de impactación mucosa bronquial. No observo nódulos pulmonares sospechosos. Los pequeños nódulos de 4 mm no han variado. Corazón y vasos del mediastino de calibre conservado. Calcificación severa de los tres vasos coronarios. No se demostró lesiones óseas sospechosas.
Impresión: Sin evidencias de diseminación torácica. Ateromatosis aorto-coronaria.